Informe de TC de tórax

Hallazgos:
Traquea y bronquios principales permeables. Múltiples nódulos y masas pulmonares de distribución difusa y al azar, la mayor de ellas en el segmento basal anterior derecho mide 31 mm y en el segmento apicoposterior izquierdo, la cual mide 26 mm. Se asocian a engrosamiento de los septos interlobulillares de predominio en lóbulos superiores. Atelectasia condensante parcial del LII y completa en la língula. Derrame pleural bilateral, mayor a izquierda con engrosamiento nodular en la pleura parietal del LII. Prominencia de la arteria pulmonar derecha, mide 30 mm. Múltiples adenopatías mediastínicas e hiliares bilaterales que asociadas a los nódulos descritos determinan obstrucción del bronquio del segmento lateral del lóbulo medio, el del segmento superior del LII y para el bronquio de la língula. Masa mediastínica anterior de 60 mm, heterogénea y lobulada. Lesiones focales hipovasculares en bazo e hígado y nódulos en partes blandas de la pared abdomino torácica. Placas de ateroma calcificadas aórticas y coronarias. Marcada escoliosis dorsal. Masa tiroidea izquierda heterogénea.

Impresión diagnóstica:
Múltiples nódulos y masas pulmonares, mediastínicas, hepaticas, esplénicas y de partes blandas sugerentes de implantes secundarios asociados a adenopatías mediastínicas e hiliares bilaterales que determinan obliteración de bronquios segmentarias con atelectasias condensantes adyacentes. Derrame pleural bilateral, mayor a izquierda. Prominencia de arteria pulmonar derecha. Ateromatosis aórtica y coronarias.